Tomografía computada de tórax

Hallazgos:
Vía aérea principal permeable. No se observa focos de condensación. Se ha resuelto el foco de vidrio esmerilado del lóbulo superior izquierdo y el nódulo subsólido basal derecho. Los nódulos sólidos bilaterales de distribución aleatoria no muestran cambios en número ni tamaño, el mayor mide 7 mm en el segmento basal lateral del lóbulo inferior izquierdo. No se observa derrame pleural. Grandes vasos mediastínicos de calibre normal, la vena innominada tiene curso retroaórtico, como variante anatómica. Corazón de tamaño normal, no se observa derrame pericárdico. Linfonodos mediastínicos normales. Esqueleto torácico sin lesiones infiltrativas.

Impresión:
Resolución del vidrio esmerilado izquierdo y del nódulo subsólido basal derecho. Nódulos pulmonares sólidos bilaterales, de naturaleza indeterminada, estables.